Informe de TC de tórax

Hallazgos:
Examen técnicamente adecuado, con buena opacificación de la arteria pulmonar y sus ramas. No se observa defectos de llene en el árbol arterial pulmonar compatibles con trombos. Tronco de la arteria pulmonar de calibre normal, mide 21 mm de diámetro. Cámaras cardiacas de tamaño conservado, con relación VD/VI < 1. Restantes vasos mediastínicos sin alteraciones. Adenopatía hiliar derecha de 8 mm. No se observan adenopatías mediastínicas. Adenopatías axilares y retropectorales bilaterales de hasta 14 mm. Superficies pleurales y pericardio sin alteraciones. Árbol traqueo-bronquial principal permeable. Múltiples opacidades en vidrio esmerilado bilaterales, que comprometen todos los segmentos, con predominio del LID y al menos dos opacidades nodulares confluentes en el segmento apical del lóbulo superior derecho de mayor densidad de hasta 12 mm. Esqueleto torácico sin lesiones traumáticas ni infiltrativas evidentes.

Impresión:
Examen sin evidencias de tromboembolismo pulmonar. Opacidades en vidrio esmerilado bilaterales, con predominio en LID, que pudiesen corresponder a proceso inflamatorio - infeccioso en evolución. Adenopatías axilares y retropectorales bilaterales e hiliar derecha, inespecíficas.